TC de tórax
Hallazgos: Examen limitado por artefacto de movimiento. Árbol tráqueo-bronquial principal permeable. Grandes vasos mediastínicos de calibre normal. Pulmones moderadamente insuflados, sin imágenes de condensación ni nódulos. Bandas atelectásicas bilaterales, de predominio a izquierda. No se observa derrame pleural. No se observa linfonodos mediastínicos aumentados de tamaño. Linfonodos para-aórticos y retrocrurales aumentados de tamaño, sin cambios. Cardiomegalia. Calcificaciones en arterias coronarias. Aorta elongada con calcificaciones parietales.
Impresión: Ca de laringe operado sin signos de diseminación pulmonar. Linfonodos para-aórticos y retrocrurales aumentados de tamaño, estables en tamaño Cardiomegalia. Ateromatosis aórtica y coronaria.